Tomografía computada de tórax
Hallazgos: Árbol traqueo bronquial principal permeable. Compromiso parenquimatoso del lóbulo inferior izquierdo caracterizado por focos de condensación y relleno alveolar en los lóbulos inferiores, con mayor extensión a derecha. Atelectasia parcial de lóbulo inferior derecho. Derrame pleural bilateral, moderado a derecha y leve a izquierda. Pericardio sin alteraciones. Corazón aumentado de tamaño en forma global, con extensas placas calcificadas coronarias. Marcapasos ubicado en el tercio superior del hemitórax izquierdo con electrodos continuos con extremos distales en la aurícula y ventrículo derechos. Grandes vasos mediastínicos de trayecto conservado. La arteria pulmonar presenta dilatación leve, mide hasta 30 mm. Extensas placas calcificadas aorticas y de vasos supraaórticos. Múltiples linfonodos mediastínicos. Adenopatía prevascular de hasta 11 mm. Secuelas de fracturas costales a izquierda. Alambres de esternotomía continuos. Ascitis leve.
Impresión: Compromiso alveolar de los lóbulos inferiores, de aspecto inflamatorio infeccioso. Moderado derrame pleural bilateral, mayor a derecha. Cardiomegalia. Ateromatosis aorto- coronaria y vasos supraaórticos. Leve dilatación de la arteria pulmonar. Adenopatías mediastínicas prevasculares. Ascitis leve.